TC de tórax
Descripción de hallazgos: Arbol tráqueo bronquial principal permeable. No se evidencian focos de condensación pulmonar. Escasas y pequeñas áreas de enfisema centro-lobulillar aisladas. En este control ha desaparecido el pequeño nódulo del segmento ápico posterior del lóbulo superior izquierdo. No se evidencia signos de derrame pleural ni neumotórax. Grandes vasos mediastínicos de calibre y trayecto conservado. No se evidencian linfonodos aumentados de tamaño ni mediastínico ni hiliar. Corazón de tamaño conservado.
Impresión: Escasas y pequeñas áreas de enfisema centro-lobulillar sin cambio en relación a examen previo.